Tomografía computada de tórax

Descripción de hallazgos:
Se compara con tomografía computada previa del 02/03/2018. Cánula de traqueostomía en posición adecuada. Vía aérea principal permeable. Persisten los focos de condensación y atelectasia global de ambos lóbulos inferiores y pequeños focos de condensación en lóbulos superiores. Se ha sumado pequeño foco de atenuacion en vidrio esmerilado en el segmento apicoposterior del lóbulo superior izquierdo. Derrame pleural derecho laminar, sin cambios. Grandes vasos mediastínicos de trayecto y calibre normales. Linfonodos mediastínicos sin cambios. Corazón de tamaño dentro rangos normales. No se observa derrame pericárdico.